Tomografía computada de tórax
Hallazgos: Árbol traqueo bronquial permeable. Tubo endotraqueal con su extremo distal a 24 mm de la carina. Patrón en mosaico bilateral, con menor número de estructuras vasculares en las áreas hipodensas. Foco de condensación y atelectasia de gran parte del lóbulo inferior derecho. Otros pequeños focos de relleno alveolar peribroncovasculares en el lóbulo medio y lóbulo inferior izquierdo Algunas bandas parenquimatosas bibasales mayor a izquierda. Derrame pleural bilateral escaso. Leve derrame pericárdico. Corazón de tamaño conservado. Placas ateromatosas en aorta y troncos supraaórticos. Catéter yugular derecho, con su extremo distal en aurícula derecha. Catéter yugular izquierdo con su extremo distal en vena cava superior. Tronco de la arteria pulmonar mide 45 mm. Linfonodo retrocrural izquierdo de 10 mm en el eje menor. Esqueleto torácico sin lesiones traumáticas ni destructivas evidentes.
Impresión: Signos de condensación y atelectasia en lóbulo inferior derecho y pequeños focos de relleno alveolar bilaterales.. Signos de hipertensión pulmonar. Derrame pleural laminar. Adenopatía retrocrural izquierda, inespecífica. Ateromatosis de la aorta y troncos supraaórticos.